Hallazgos:
Patrón micronodular de distribución perilinfática, asociado a múltiples nódulos y masas de predominio en lóbulos superiores, con algunas calcificaciones heterogéneas de hasta 58 mm, y a distorsión del parénquima con retracción, engrosamiento y calcificaciones pleurales, retracción de ambos hilios pulmonares a cefálico, engrosamiento septal, bronquiectasias por tracción y amputación de bronquios para los segmentos apicales bilaterales. Resto de la vía aérea central permeable. Nódulo pleural parcialmente calcificado de 14 mm (imagen 197). Enfisema paraseptal en el ápice pulmonar izquierdo con adyacente con bula de 16 mm que se proyecta al mediastino adyacente. No se identifica derrame pleural ni neumotórax. Corazón de tamaño normal. No se identifica derrame pericárdico. Grandes vasos mediastínicos de tres de calibre normales. Múltiples adenopatías hiliares y mediastínicas calcificadas, algunas con patrón en "cáscara de huevo" de hasta 14 mm. No se identifican lesiones óseas traumáticas ni destructivas.

Impresión:
Compatible con silicosis en etapa de fibrosis masiva progresiva. Nódulo pleural izquierdo indeterminado, se sugiere controlar. Enfisema paraseptal leve.